TOMOGRAFÍA COMPUTADA DE TÓRAX
HALLAZGOS: Tráquea y bronquios principales permeables. Condensación del LID comprometiendo los segmentos basales. No se observa imagen sugerente de cavitacion. Condensación subsegmentaria en el LII. No se identifican nódulos mayores de 5 mm. Derrame pleural bilateral leve a derecha, laminar a izquierda. No se observan linfonodos mediastínicos mayores de 10 mm. Corazón de tamaño normal. Pericardio sin alteraciones. Grandes vasos mediastínicos de trayecto y calibre normal. Catéter venoso central subclavio derecho con extremo distal en vena cava superior. Esqueleto torácico sin lesiones óseas aspecto agresivo. En los segmentos visibles del abdomen se observa hepatomegalia asociado a edema periportal.
IMPRESIÓN DIAGNÓSTICA: Condensaciones en ambos lobulos inferiores compatible con focos neumónicos. Derrame pleural bilateral, leve a derecha, laminar a izquierda. Hepatomegalia asociado a edema periportal.